Tomografía computada de tórax
Descripción de hallazgos: Árbol traqueo bronquial principal permeable. Múltiples nódulos pulmonares bilaterales, que se observan de mayor tamaño que en estudio previo, a modo de ejemplo, el mayor de ellos ubicado en el segmento basal anterior del lóbulo derecho mide actualmente 21 mm y en el estudio anterior medía 11 mm. Además se observa aparición de múltiples nuevos nódulos. Ha aparecido leve derrame pleural derecho. Grandes vasos mediastínicos de calibre y trayecto normal. Algunas placas de ateroma calcificadas en arco aórtico. Reservorio de quimioterapia en hemitórax derecho en región antero - superior, con catéter venoso central yugular ipsilateral, con extremo distal en aurícula derecha. Corazón de tamaño conservado. Adenopatías mediastínicas subcarinales e hiliares derechas de hasta 12 mm. de mayor tamaño que en estudio previo. Nódulo tiroideo en lóbulo izquierdo, sin cambios con respecto a estudio previo. Persisten las pequeñas lesiones escleróticas nodulares en el manubrio esternal y en el cuerpo vertebral de T10, sin cambios significativos con respecto a estudio previo. No han aparecido otras lesiones óseas sospechosas.
Impresión: Aumento de tamaño y número de los nódulos pulmonares. Adenopatías mediastínicas no evidentes en estudio previo. Leve ateromatosis aórtica. Nódulo tiroideo izquierdo, sin cambios.